Informe de TC de tórax

Hallazgos:
Examen técnicamente adecuado, con buena opacificación de la arteria pulmonar y sus ramas. No se observan defectos de llene en el árbol arterial pulmonar compatibles con trombos. Tronco de la arteria pulmonar de 27 mm de diámetro. Cámaras cardiacas de tamaño conservado, con relación VD/VI < 1. Grandes vasos mediastínicos sin alteraciones. No se observan linfonodos mediastínicos aumentados de tamaño. Superficies pleurales y pericardio sin alteraciones. Árbol traqueo-bronquial principal permeable. Focos de vidrio esmerilado difusos en todos los lóbulos de distribución predominantemente periférica y peribroncovascular de mayor extensión en todos los campos pulmonares. Focos bibasales de consolidacióm no visibles en examen previo. Tubo endotraqueal a 22 mm de la carina. Piccline derecho con extremo insinuado a aurícula derecha. Son nasogástrica, con extremo en curvatura mayor. Resto sin modificaciones significativas.

Impresión diagnóstica:
Examen sin evidencias de tromboembolismo pulmonar. Progresión de los focos de vidrio esmerilado y condensación, respecto a estudio previo, compatible con neumonía por Covid.